Hallazgos:
Árbol traqueo-bronquial principal permeable. Pulmones bien insuflados. No se observa focos de condensación. Algunas áreas de retículo subpleural en língula, lóbulo medio y lóbulos inferiores. Bronquiolectasias y bandas parenquimatosas en segmento superior y basal posterior de LID. Pequeñas áreas de enfisema centroacinar en ambos pulmones. No se observan nódulos mayores a 4 mm. No se observa derrame pleural ni pericárdico. Corazón de tamaño normal. Calcificaciones coronarias. Como variante anatómica se observa arco aórtico bovino. No se identifica la vena yugular interna izquierda ni la porción medial de la vena subclavia izquierda; el medio de contraste ingresa a la circulación venosa central desde colaterales en porción superior de tórax, por las venas mamarias. Restantes vasos mediastínicos de calibre y trayecto normales. Calcificaciones parietales en aorta y subclavia derecha No se observa linfonodos mediastínicos aumentados de tamaño. Espondilosis dorsal multisegmentaria. No se observa lesiones óseas traumáticas. Hiperdensidad difusa de cuerpos vertebrales de C6 y C7. Calcificaciones en mama derecha. Defecto diafragmático anterior, con protrusión de tejido adiposo abdominal.

Impresión:
Signos de trombosis venosa crónica subclavia y yugular izquierda. Leve fibrosis pulmonar. Enfisema pulmonar leve. Esclerosis de cuerpos vertebrales cervicales inferiores, que pudiera corresponder a compromiso secundario. Ateromatosis aórtica y subclavia derecha.